Hallazgos: Árbol traqueo-bronquial principal permeable. Pulmones adecuadamente insuflados, sin imágenes de condensación. Persiste nódulo sólido de 4 mm en segmento anterior del LSI. Superficies pleurales y pericardio sin alteraciones. Corazón de tamaño normal. Grandes vasos mediastínicos de trayecto y calibre normales. El tronco de la arteria pulmonar mide 25mm. No se observan linfonodos mediastínicos aumentados de tamaño. Esqueleto torácico sin lesiones
Impresión: Nódulo pulmonar izquierdo sin cambios respecto a estudio anterior.